Tomografía computada de tórax

Hallazgos:
Examen técnicamente adecuado, con buena opacificación de la arteria pulmonar y sus ramas. No se observan defectos de llene endovasculares en el árbol arterial pulmonar compatibles con trombos. Tronco de la arteria pulmonar de 22 mm de diámetro. Relación VD/VI < 1. Ambos valores en rango normal. Restantes vasos mediastínicos sin alteraciones. Corazón de tamaño normal. No se observa derrame pericárdico. No se observan linfonodos mediastínicos aumentados de tamaño. Derrame pleural bilateral de moderada cuantía, asociado a atelectasia pasiva de los segmentos posterobasales de ambos pulmones. No se observan sin imágenes de condensación ni nódulos mayores de 5 mm. Esqueleto torácico sin lesiones óseas destructivas.

Impresión:
Examen negativo para tromboembolismo pulmonar. Derrame pleural bilateral de moderada cuantía.